TC de tórax

Descripción de hallazgos:
Tráquea y bronquios de calibre normal, permeable. Algunas secreciones traqueobronquiales. No se identifican focos de condensación. Pequeños nódulos pulmonares de 3 mm, uno subpleural en lóbulo superior derecho (imagen 133) y otro en lóbulo superior izquierdo (imagen 129), sin cambios. No se han agregado lesiones nodulares pulmonares de aspecto sospechoso. Atelectasia subsegmentaria en segmento medial del lóbulo medio. Leve dilatación de la aorta ascendente, que mide 41 mm. Escasas placas parietales hipodensas aórticas. Superficies pleurales y pericardio sin alteraciones. Corazón de tamaño normal. Tenues calcificaciones en vasos coronarios. No se identifican adenopatías mediastínicas. Esqueleto torácico sin lesiones infiltrativas ni traumáticas evidentes.

Impresión:
Dos pequeños nódulos pulmonares, sin cambios. Leve dilatación de la aorta ascendente. Ateromatosis aortocoronaria.